TC DE TÓRAX

DESCRIPCIÓN DE HALLAZGOS:
Vía aérea principal permeable, con persistencia del engrosamiento de las paredes bronquiales del lóbulo inferior derecho. Menor volumen pulmonar derecho especialmente en el lóbulo inferior. Derrame pleural marginal. Leve neumotórax izquierdo, con tubo de pleurostomía insinuado en el tórax, que ingresa por la pared lateral izquierda entre la cuarta y quinta costilla, con extremo distal en el tercio medio anterior del hemitórax izquierdo. Persisten las bandas parenquimatosas densas asociadas a bronquiolectasias por tracción y algunos fenómenos de retracción en el pulmón derecho, de aspecto cicatricial. Derrame pleural izquierdo de moderada cuantía con aumento de densidad de hasta 50 UH asociado a algunas burbujas aéreas. Tronco de la arteria pulmonar de calibre conservado, con prominencia de las ramas pulmonares principales. Aorta torácica elongada, con extensas placas de ateroma parcialmente calcificadas y en troncos principales, con dilatación de su porción ascendente, sin cambios respecto a examen previo. Corazón de tamaño conservado, persiste engrosamiento parietal del ventrículo izquierdo. Calcificaciones en arterias coronarias, en plano valvular mitral y válvula aórtica. Linfonodos mediastínicos e hiliares de tamaño normal. Sonda enteral avanzada hasta el abdomen.

IMPRESIÓN:
Derrame pleural izquierdo moderado compatible con hemotórax. Neumotórax izquierdo marginal, con tubo de drenaje pleural in situ, según descripción. Leve derrame pleural derecho, atelectasia y bandas cicatriciales de predominio basal Ateromatosis cálcica aórtica, de troncos supraaórticos y de arterias coronarias y dilatación de aorta ascendente. Hipertrofia ventricular izquierda. Valvulopatía aórtica.